TC de tórax
Hallazgos: Adecuada opacificación de la arteria pulmonar y sus ramas. No se observan defectos de llene en el árbol arterial pulmonar compatibles con trombos. El tronco de la arteria pulmonar mide 29 mm. Cámaras cardíacas de tamaño conservado, con relación VD/ VI menor a 1. Grandes vasos mediastínicos de trayecto y calibre normales. Catéter venoso subclavio derecho con extremo distal en aurícula derecha. No se observan linfonodos mediastínicos mayores de 10 mm. Árbol traqueo bronquial principal permeable. Cánula de traqueostomía bien posicionado. No se observa focos de condensación. Condensación y atelectasia los lóbulos inferiores, con bronquios permeables en los lóbulos inferiores, sin cambios significativos respecto estudio previo. No se observa derrame pleural. Sonda enteral avanzada en estómago. Resto del examen sin variación.
Impresión: Examen sin evidencia de tromboembolismo pulmonar. Atelectasias basales bilaterales, sin cambios respecto estudio previo. Resto del examen sin cambios.